Tomografía computada de tórax
Hallazgos: Moderado derrame pleural bilateral asociado a atelectasia pasiva de la región posterior de lóbulos superiores e inferiores, con bronquios permeables. El corazón y grandes vasos son de calibre y trayecto normal, no se demostró linfoadenopatías mediastínicas. Calcificación ateromatosa leve de la aorta torácica. El pericardio fino y sin derrame. La vía aérea central permeable, pulmones poco insuflados, no se demostró masas o nódulos pulmonares sospechosos. Fenómenos degenerativos disco vertebrales dorsales, no se demostró lesiones óseas destructivas.
Impresión: Sin evidencia de diseminación torácica. Moderado derrame pleural bilateral asociado a atelectasias. Ateromatosis cálcica aórtica.